Informe de TC de tórax
Hallazgos: Vía área principal permeable. No se observa focos de condensación. Nódulo de 4 mm en el segmento anterior del lóbulo superior derecho. Nódulo de 3 mm en el segmento anterior del lóbulo superior izquierdo. No se observa derrame pleural ni neumotórax. Grandes vasos mediastínicos de trayecto y calibre conservados, con algunas placas de ateromas parietales aórticos. No se observa linfonodos mediastínicos aumentados de tamaño Cámaras cardíacas de tamaño normal.
Impresión: Nódulos pulmonares bilaterales de naturaleza indeterminada. Ateromatosis aórtica.